Descripción de hallazgos:
Árbol tráqueo-bronquial principal permeable. Tubo endotraqueal a 39 mm de la carina. Grandes vasos mediastínicos de trayecto y calibre normal. Pulmones bien insuflados. Se observan atelectasias de segmentos basales posteriores de ambos lóbulos inferiores asociado a derrame pleural bilateral leve. Mínimo neumotórax residual apical. Tubo pleural que ingresa por cuarto espacio intercostal anterior, con extremo distal a nivel del lóbulo superior izquierdo. No se observa linfonodos mediastínicos aumentados de tamaño. Corazón de tamaño normal. Pericardio sin alteraciones. Sonda nasoenteral En region axilar izquierda se observa aumento de densidad de partes blandas asociado a imágenes sugerentes de colecciones residuales (pseudoaneurisma tratado). Cambios quirúrgicos en arteria subclavia y axilar izquierda.

Impresión:
Derrame pleural bilateral asociado a fenómenos atelectásicas bibasales. Mínimo neumotórax apical residual.